ANTECEDENTES: Neumonía. Tromboembolismo pulmonar.
HALLAZGOS: En el territorio vascular pulmonar no se observan defectos de llene que sugieran trombos. El tronco de la arteria pulmonar mide 32 mm. Corazón de tamaño normal. Aorta torácica de trayecto y calibre conservado. Persisten las adenopatías mediastínicas sin cambios significativos. Tráquea y bronquios permeables. Engrosamiento bronquial bilateral. Bronquiectasia aislada en el segmento posterior del lóbulo superior derecho. Focos de relleno alveolar y vidrio esmerilado bilaterales, que en el lóbulo inferior izquierdo se asocian a opacidades nodulares centrolobulillares con atenuación en vidrio esmerilado. El compromiso pulmonar es de mayor extensión que en estudio anterior, al igual que el engrosamiento bronquial. No se observa derrame pleural. Adenopatías cervicales inferiores y axilares bilaterales que estaban presente también en el estudio anterior. Adenopatías retrocrurales. No se observan lesiones óseas destructivas.
IMPRESIÓN: Examen sin hallazgos sugerentes de tromboembolismo pulmonar. Aumento de los signos inflamatorios bronquiales y mayor extensión del compromiso compromiso inflamatorio - infeccioso pulmonar. En el diagnóstico etiológico cabe mencionar una etiología bacteriana y viral. Adenopatías descritas previamente sin cambios significativos.